Descripción de hallazgos:
Examen técnicamente adecuado, con buena opacificación de la arteria pulmonar y sus ramas. Defecto de llene intraluminal, alargado y marginado hacia la pared arterial, ubicado desde la bifurcación de la arteria pulmonar derecha, que se extiende a la arteria interlobar, rama del segmento superior del LID y rama del segmento anterior del LSD, compatible con un trombo de aspecto crónico. No se observan otros defectos de llene endovasculares. Tronco de la arteria pulmonar de 26mm de diámetro. Relación VD/VI < 1. Corazón aumentado de tamaño, principalmente cavidades izquierdas. Grandes vasos mediastínicos de calibre normal. Aorta con múltiples placas ateromatosas calcificadas. Linfonodos mediastínicos de tamaño normal. No se observa derrame pleural ni pericárdico. Árbol traqueo-bronquial principal permeable. Pulmones adecuadamente insuflados, sin imágenes de condensación ni nódulos sospechosos.

Impresión:
Tromboembolismo pulmonar lobar y segmentario derecho de aspecto crónico. Ateromatosis cálcica aortica.